Tomografía computada de tórax
Hallazgos: Árbol traqueo-bronquial principal permeable. No se observa imágenes de condensación. Nódulo subsólido de 5 mm en el segmento superior del lóbulo inferior derecho (imagen 146). Pequeño linfonodo subpleural en la cisura horizontal de 4 mm ni nódulos. Superficies pleurales y pericardio sin alteraciones. Corazón de tamaño normal. Grandes vasos mediastínicos de trayecto y calibre normales. Placas de ateroma calcificadas en el arco aórtico, vasos supraaórticos y en arterias coronarias. No se observan linfonodos mediastínicos aumentados de tamaño. Esqueleto torácico sin lesiones destructivas. Espondilosis dorsal. Algunas calcificaciones en ambas mamas.
Impresión diagnóstica: Pequeño nódulo subsólido derecho, indeterminado. Calcificaciones en ambas mamas que sugieren estudiar de forma dirigida.